TC DE TÓRAX

HALLAZGOS:
Árbol traqueo bronquial principal permeable. Grandes vasos mediastínicos de calibre y trayecto habitual. Como variante se observa arteria subclavia derecha aberrante. Pulmones adecuadamente insuflados, sin focos de condensación evidente. Comprometiendo el segmento medial y anterior del lóbulo inferior derecho se observa una masa de 4.5 cm, alargada, que comprime parcialmente el bronquio del segmento anterior del LID. En el segmento lateral del lóbulo anterior derecho se observa un tres nódulos sólidos entre 13 y 6 mm, dos de ellos adyacentes a la superficie pleural. En el segmento posterior del lóbulo inferior izquierdo se observan tres nódulos sólidos entre 3 y 9 mm. Múltiples nódulos sólidos distribuidos azarosamente menores a 10 mm, compatible con implantes secundarios. Linfonodos mediastínicos de tamaño normal. No se observa derrame pleural. Corazón de tamaño normal. No se observa derrame pericárdico. En el plano subcutáneo de la pared anterior del tórax se observan tres nódulos sólidos el mayor de ellos a izquierda de 12 mm. A derecha se observa otro nódulo sólido de 15 mm, entre el músculo dorsal ancho y el serrato anterior, que realza con el contraste.

IMPRESIÓN DIAGNÓSTICA:
Masa pulmonar en el lóbulo inferior derecho, asociado a múltiples nódulos sólidos que impresionan de origen metastático. Nódulos en los planos subcutáneos, con características de implantes secundarios. Arteria subclavia derecha aberrante.